Informe de TC de tórax

Hallazgos:
Calcificaciones parietales de la raíz de la aorta ascendente por su aspecto anterior lateral derecho y posterior, también se identifican placas de ateroma calcificado marginal en su porción tubular cercano al origen del cayado aórtico. Calcificaciones parietales en cayado aórtico, aorta descendente y origen de tronco braquiocefálico y arteria subclavia izquierda. La aorta ascendente es de calibre normal, presenta una distancia desde su aspecto libre a la pared torácica anterior de 27 mm. Resto de grandes vasos mediastínicos de trayecto y calibre normales. Corazón de tamaño normal. Extensa ateromatosis cálcica de arterias coronarias. No se observa derrame pleural. Pericardio sin alteraciones. Linfonodo mediastínico en la ventana aortopulmonar de 8 mm. Linfonodo calcificado paratraqueal inferior derecho. Árbol tráqueo-bronquial principal permeable. No se identifican focos de condensación. Cambios fibro-cicatriciales en el lóbulo superior izquierdo en relación al segmento ápico-posterior adyacente a la cisura asociado a la presencia de calcificaciones distróficas y tracción discreta del parénquima adyacente. A este nivel se observa una imagen de partes blandas asociado, que puede corresponder a la parte el proceso cicatricial. Esqueleto torácico sin lesiones traumáticas ni infiltrativas evidentes.

Impresión:
Ateromatosis cálcica aórtica de troncos supraaórticos en los segmentos descritos. Ateromatosis cálcica coronaria extensa. Cambios cicatriciales y calcificaciones en el lóbulo superior izquierdo. La presencia de una imagen con densidad partes blandas a este nivel posiblemente también corresponde a cambios cicatriciales. Por seguridad se sugiere controlar.